TC DE TÓRAX

HALLAZGOS:
Sospecha de neoplasia oculta, con compromiso torácico, sospecha de daño hepático crónico, monorrena quirúrgica. Hallazgos. Vía aérea principal permeable. Dilatación bronquial cilíndrica y quística en lóbulo medio y lóbulos inferiores. No se observa focos de condensación. Cisura accesoria en el lóbulo superior izquierdo, como variante anatómica. Pequeño nódulo calcificado apical derecho, benigno. Opacidad nodular con calcificación excéntrica y finas prolongaciones hacia la superficie pleural en el segmento apicoposterior de lóbulo superior izquierdo, de 11 mm. Otro nódulo sólido de 7 mm en el segmento anterior del lóbulo superior izquierdo en contacto con las estructuras broncovasculares. Atelectasia de morfología redonda en el segmento basal posterior del lóbulo inferior izquierdo. Líquido pleural laminar a izquierda. Grandes vasos mediastínicos permeables. Leve dilatación del arco aórtico distal y de la aorta ascendente proximal a 31 mm, la aorta de trayecto tortuoso. Algunas calcificaciones parietales en aorta. Corazón de tamaño normal, no se observa derrame pericárdico. Leve aumento de tamaño de la tiroides a expensas del lóbulo derecho. No se identificaron adenopatías mediastínicas. Pequeños linfonodos hiliares derechos de hasta 7 mm. Pequeña hernia hiatal por deslizamiento. Sin lesiones óseas de carácter infiltrativo.

IMPRESIÓN:
Bronquiectasias bilaterales. Líquido laminar pleural izquierdo y atelectasia redonda basal izquierda. Opacidad nodular focal apical derecha y pequeño nódulo del lóbulo superior izquierdo, de naturaleza indeterminada. Se sugiere controlar. Bocio leve. Ateromatosis aórtica.